TC de tórax

Antecedentes clínicos:
Hemoptisis.

Descripción de hallazgos:
En el territorio vascular pulmonar no se observan defectos de llene que sugieran trombos. El tronco de la arteria pulmonar de calibre conservado, mide 23 mm. Corazón de tamaño normal, sin signos de sobrecarga derecha. Aorta torácica de trayecto y calibre conservado. La arteria bronquiales se observan de calibre normal, de hasta 1,5 mm. En ambos lados observan arterias bronquiales que nacen en la región cervical (tronco tirocervical). Linfonodos hiliares y mediastínicos de tamaño normal. Tráquea y bronquios permeables. No se observan focos de condensación o nódulos mayores de 5 mm. Focos de aumento atenuación en vidrio esmerilado bilaterales, mayor en el lóbulo superior derecho que por el antecedente sugiere contenido hemático en el espacio aéreo. Superficies pleurales normales. Estructura ósea sin lesiones.

Impresión:
Focos de vidrio esmerilado bilateral que sugieren contenido hemático en el espacio aéreo. Arterias bronquiales ectópicas cervicales.